Tomografía computada de tórax
Hallazgos: Examen técnicamente adecuado, con buena opacificación de la arteria pulmonar y sus ramas. No se observan defectos de llene en el árbol arterial pulmonar compatibles con trombos. Tronco de la arteria pulmonar de 26 mm de diámetro. Cámaras cardiacas de tamaño conservado, con relación VD/VI < 1. Calcificación valvular mitral. Grandes vasos mediastínicos sin alteraciones evidentes. No se observan linfonodos mediastínicos aumentados de tamaño. Superficies pleurales y pericardio sin alteraciones. Árbol traqueo-bronquial principal permeable. Atenuación en vidrio esmerilado parcheado en lóbulo superior izquierdo asociado a atelectasia del segmento lingular inferior. Opacidad nodular de 12 mm en el segmento lateral del lóbulo medio y de 9 mm en el segmento basal posterior del lóbulo inferior derecho. Nódulo de 7mm en el segmento basal lateral del lóbulo inferior derecho. Escaso enfisema centrolobulillar. Incidentalmente se observa un cálculo de 20 mm intravesicular. Esqueleto torácico sin lesiones traumáticas ni infiltrativas evidentes.
Impresión diagnóstica: Examen sin evidencias de tromboembolismo pulmonar. Opacidades en vidrio esmerilado en lóbulo superior derecho y opacidades nodulares en lóbulo medio e inferior derecho. Considerar origen inflamatorio-infeccioso dentro del diagnóstico diferencial. Leve enfisema pulmonar. Nódulo sólido en lóbulo inferior derecho de naturaleza indeterminada. Colelitiasis.